Informe de TC de tórax

Hallazgos:
Tráquea permeable. Masa mediastínicas de partes blandas para traqueal derecha, de bordes parcialmente delimitados, que oblitera los planos grasos y comprime el parénquima pulmonar adyacente, con un realce heterogéneo, periférico y centro hipodenso, que pudiera corresponder a áreas de necrosis, que mide 62 x 60 x 72 mm. Desplaza las estructuras mediastínicas, hacia antero medial y comprime el bronquio fuente derecho y bronquio intermedio, que muestran lumen filiforme, condicionando una atelectasia del LM y LID, asociado a un ascenso diafragmático ipsi lateral, sugerente de compromiso del nervio frénico ipsilateral. Derrame pleural moderado distribuido en las áreas de declive, que impresionan no loculado. Numerosas adenopatías mediastínicas paratraqueales superiores, retrotraqueales y cervicales bajas derechas, estas últimas agrupadas, con centro hipodenso y realce periférico, asociado a algunas burbujas aéreas en su interior, que pueden estar en contexto de cambios flegmonosos, de 49 x 43 mm. No se observan imágenes de condensación ni nódulos en el pulmón izquierdo. Engrosamiento septal interlobulillar apical derecho, que pudiera corresponder a congestión linfática o a áreas de linfangitis carcinomatosa. Corazón de tamaño normal. Aorta y arteria pulmonar y sus ramas de calibre normal. Tronco de la arteria pulmonar mide 23 mm. Vena cava superior desplazada hacia anterior. Compresión del lumen venoso a nivel de la confluencia yugulo subclavia y vena braquio cefálica derechas. Vena ácigos disminuida de calibre y comprimida por la masa adyacente. No se observan lesiones óseas destructivas en el esqueleto torácico. Masa de partes blandas visualizada parcialmente en fase sin contraste en la fosa iliaca derecha, adyacente a la pared anterior del colon ascendente que mide 65 x 84 mm.

Impresión:
Masa de partes blandas en mediastino medio de aspecto neoplásico, asociado a atelectasia de LM y LID. Dado los antecedentes clínicos e imageneológicos considerar como posible etiología una metástasis de primario pelviano. Masa pelviana intra abdominal, de aspecto neoplásico. Adenopatías mediastínicas derechas, y cervicales bajas, con un conglomerado a derecha que presenta cambios flegmonosos. Derrame pleural derecho no loculado. Ateromatosis aórtica.